Tomografía computada de tórax

Hallazgos:
Aorta es de calibre normal y curso tortuoso. Mide 29 mm a nivel valvular, 43 mm a nivel sinusal, 31 mm en la unión sinutubular, 37 mm en tercio medio de aorta ascendente, 34 mm en arco aórtico, 32 mm en tercio proximal de aorta descendente 31 mm en tercio medio y 31 mm en tercio distal. No se observan defectos de llene sugerentes de trombos. Se identifica anillo de prótesis aórtica en tercio medio de aorta descendente. Troncos supraaórticos permeables y de calibre normal. La aorta descendente torácica se encuentra acodada en tercio distal sin determinar estenosis significativa, lo que estaba presente en estudio anterior En cara posterior de este segmento se origina bypass que se encuentra permeable en su porción proximal. Arteria pulmonar a de calibre normal. Cámaras cardiacas de tamaño límite superior, sin desviación de septo y con relación VD/VI menor a 1. Árbol tráqueo-bronquial principal permeable. Pulmones bien insuflados, con una banda atelectásica en LSI. No se observa derrame pleural. No se observa linfonodos mediastínicos aumentados de tamaño. Hernia hiatal por deslizamiento.

Impresión:
Control diseccion operada sin evidencia de dilatación ni estenosis en aorta torácica. Prótesis vascular permeable, sin signos de complicaciones. Acodadura en el tercio medio-distal sin cambios.